TC DE TÓRAX

HALLAZGOS:
Árbol traqueobronquial principal permeable. Algunos divertículos traqueoesofágicos, sin mayores cambios respecto al estudio anterior. Pulmones adecuadamente insuflados. No se observa focos de condensación. No se observa nódulos pulmonares de aspecto sospechoso. Superficie pleural y pericárdica sin alteraciones. Corazón de tamaño normal. Grandes vasos mediastínicos de trayecto y calibre conservados, el tronco de la arteria pulmonar mide 23 mm. Escasas calcificaciones parietales aórticas. No se observa linfonodos hiliares o mediastínicos aumentados de tamaño. No se observa lesiones de aspecto traumático ni sustitutivo en el esqueleto torácico. Nódulos tiroideos bilaterales, de leve menor tamaño que en estudio anterior.

IMPRESIÓN DIAGNÓSTICA:
Examen sin hallazgos de diseminación secundaria en el tórax. Divertículos traqueoesofágicos. Nódulos tiroideos bilaterales.